Tomografía computada de tórax
Hallazgos: Aorta torácica de calibre y trayecto conservados en todos sus segmentos. No se identifican aneurismas ni flaps de disección. Placas de ateromas calcificadas en el arco aórtico y placas hipodensas en la aorta descendente. Válvula aórtica tricuspídea. Las medidas de la aorta: Anillo valvular aórtico: 24 x 18 mm. Porción sinusal: 28 mm. Unión sino-tubular: 26 mm. Aorta ascendente proximal: 31 mm. Aorta ascendente distal: 36 mm. Arco aórtico transverso: 32 mm. Arco aórtico distal: 33 mm. Istmo: 27 mm. Aorta descendente: 24mm. Aorta infradiafragmática: 23 mm. Aorta a la altura del tronco celíaco: 22 mm. Aorta a la altura de la arteria mesentérica superior: 18 mm. Aorta de la altura de las arterias renales: 16 mm. Aorta infrarrenal: 15mm. El tronco de la arteria pulmonar mide 30 mm de diámetro, con relación AP/Ao menor de 1. Vasos supraaórticos de calibre y trayecto normales, con algunas placas de ateromas calcificadas en el origen de la arteria subclavia izquierda, que no determinan estenosis significativas. Corazón de tamaño normal. No se observa linfonodos mediastínicos aumentados de tamaño. Superficies pleurales y pericárdica sin alteraciones. Árbol traqueo-bronquial principal permeable. No se observa focos de condensación ni nódulos pulmonares de carácter sospechoso. Esqueleto torácico sin lesiones traumáticas ni infiltrativas evidentes. Ascenso de la unión esofagogástrica, configurando una pequeña hernia hiatal por deslizamiento. Como variante anatómica la arteria hepática propia se origina en la arteria mesentérica superior.
Impresión: Leve ateromatosis aórtica y de vasos supraaórticos. Pequeña hernia hiatal.